TOMOGRAFÍA COMPUTADA DE TÓRAX
DESCRIPCIÓN DE HALLAZGOS: Árbol tráqueo bronquial principal permeable. Tubo traqueal con extremo distal a 51 mm de la carina. Secreciones en el lumen de la tráquea y bronquios fuentes. Dos tubos de drenaje a derecha, uno con extremo distal en la región apical posterior y otro a nivel basal, este último, impresiona rodeado por parénquima pulmonar. Mínimo derrame pleural derecho, el cual se acompaña de engrosamiento y realce de las hojas pleurales, presenta algunas burbujas de gas y contenido hiperdenso de aspecto hemático. Derrame pleural laminar izquierdo. Atelectasia de gran parte del lóbulo inferior derecho y del segmento lateral del lóbulo medio. Condensación del segmento posterior del lóbulo superior derecho, rodeada de importante vidrio esmerilado que alcanza el segmento apical. Esta condensación presenta en su espesor una estructura vascular redondeada a normal de aproximadamente 7 mm (imagen 165, serie 2). Atelectasia del segmento basal posterior del lóbulo inferior izquierdo. Leve enfisema pulmonar paraseptal. Corazón de tamaño aumentado, con relación VD/VI menor de 1. No se observa derrame pericárdico. Prótesis mitral. Extensas calcificaciones coronarias y signos de revascularización miocárdica. Dilatación del tronco arteria pulmonar, alcanza 37 mm. Aorta torácica de calibre conservado, con extensas placas de ateroma de predominio hipodenso y de superficie irregular en el arco y en la porción descendente. Calcificaciones en los troncos supraaórticos. Persisten los linfonodos cervicales inferiores izquierdos y mediastínicos aumentados de tamaño, sin cambios. Alambres de esternotomía continuos. La distancia entre los segmentos esternales alcanza 7 mm en el tercio medio del cuerpo del esternón, con pequeños focos de osteólisis. Catéter yugular derecho con extremo distal en vena cava superior. Sonda enteral avanzada a abdomen. Leve enfisema de partes blandas de la pared torácica a derecha. Ha aumentado el líquido libre peritoneal.
IMPRESIÓN DIAGNÓSTICA: Condensación del lóbulo superior derecho con una imagen vascular, sugerente de pequeño pseudoaneurisma. Vidrio esmerilado en el lóbulo superior derecho, que puede corresponder a foco de hemorragia alveolar. Leve derrame pleural bilateral. Atelectasia del lóbulo inferior derecho y lóbulo medio. Dilatación de arteria pulmonar. Ateromatosis aortocoronaria. Cardiomegalia. Leve enfisema pulmonar. Adenopatías mediastínicas y cervicales inferiores, estables. Signos de dehiscencia esternal.